DESCRIPCIÓN DE HALLAZGOS: Tráquea y bronquios principales permeables. No se han agregado imágenes de condensación. Disminución significativa del tamaño y densidad de los nódulos pulmonares bilaterales que se controlan, actualmente miden entre 5 y 3 mm. A modo de ejemplo el nódulo de mayor tamaño del estudio previo ahora mide 3 mm (imagen 185, antes 12 mm). No han aparecido nuevos nódulos pulmonares. Persisten las bandas atelectásicas en língula y en ambos lóbulos inferiores, siendo actualmente mayor el compromiso del lóbulo inferior izquierdo, con atelectasias de los segmentos basales posterior y lateral. Además se ha agregado leve derrame pleural izquierdo, con densidad líquida. A derecha no se observa derrame pleural significativo. Corazón de tamaño normal. Grandes vasos mediastínicos permeables, de calibre y trayecto conservados. Catéter venoso yugular derecho con extremo distal en vena cava superior. No identifico adenopatías mediastínicas ni hiliares. No se identifican lesiones óseas de aspecto destructivo en el esqueleto torácico.
IMPRESIÓN: Significativa disminución de tamaño y densidad de los nódulos pulmonares bilaterales. Se ha agregado leve derrame pleural izquierdo, con discreto aumento del compromiso atelectásico del lóbulo inferior ipsilateral.